Tomografía computada de tórax

Descripción de hallazgos:
Árbol traqueo-bronquial principal permeable. Nódulo luminal en el bronquio segmentario basal medial el lóbulo inferior derecho, posiblemente por impactación mucosa. Algunas bronquiectasias cilíndricas en el lóbulo superior derecho y, en menor medida, en el lóbulo medio, predominando en el segmento posterior del lóbulo superior derecho. Opacidades en vidrio esmerilado en el campo pulmonar derecho, de distribución central, de predominio en el segmento posterior de LSD. Nódulo sólido de 5 mm (imagen 89) en segmento apical de LSD. Nódulo sólido de 4 mm (imagen 195) en segmento basal anterior de LID. Superficies pleurales y pericardio sin alteraciones. Corazón de tamaño normal. Grandes vasos mediastínicos de trayecto y calibre normales. Dilatación de arterias bronquiales desde la aorta descendente proximal, por su borde lateral derecho, a la altura de la carina, la mayor de 3,4 mm, esta última se dirige al hilio derecho. No se observa linfonodos mediastínicos ni axilares aumentados de tamaño. Esqueleto torácico sin lesiones infiltrativas ni traumáticas evidentes. Leve aumento difuso de tamaño de la glándula tiroides. Nódulos hipodensos hepáticos de aspecto quístico, el mayor en el lóbulo izquierdo de 31 mm. Pequeña calcificación de 3 mm en el grupo caliciliar superior del riñón izquierdo, no se observa hidronefrosis.

Impresión diagnóstica:
Focos de vidrio esmerilado pulmonares derechos compatibles con hemorragia alveolar. Dilatación de arterias bronquiales. Bronquiectasias derechas. Pequeños nódulos pulmonares derechos, inespecíficos. Quistes hepáticos. Nefrolitiasis izquierda no obstructiva.